TC de tórax
Hallazgos: Vía aérea principal permeable. Bronquiectasias cilíndricas bilaterales, con impactaciones mucosas distales. Focos de vidrio esmerilado y de relleno alveolar peribroncovasculares de distribución parcheada bilaterales, con mayor compromiso del pulmón derecho. Cambios quirúrgicos en la periferia del pulmón derecho. Algunos nódulos pulmonares periféricos peribronquiolares bilaterales, mayores a izquierda, sin cambios. No se observa cambios fibróticos pulmonares. No se observa derrame pleural. Grandes vasos mediastínicos de calibre conservado. Calcificaciones parietales aórticas y en troncos supraaórticos. Corazón de tamaño normal, no se observa derrame pericárdico. Linfonodo paratraqueal inferior derecho de 11 mm. Linfonodos hiliares derechos calcificados. Pequeños nódulos tiroideos bilaterales. Esqueleto torácico sin lesiones infiltrativas.
Impresión: Focos de condensación y vidrio esmerilado bilaterales de predominio a derecha, de aspecto inflamatorio - infeccioso. Bronquiectasias bilaterales. Ateromatosis aórtica.